Tomografía computada de tórax
Descripción de hallazgos: Árbol traqueo-bronquial principal permeable. El nódulo sólido del segmento basal lateral del lóbulo inferior derecho (imagen 139) persiste sin cambios, mide actualmente 8 mm. No han aparecido nuevos nódulos. Corazón de tamaño normal. No se observa derrame pericárdico. Grandes vasos mediastínicos sin cambios. No se observa engrosamiento ni derrame pleural. Catéter de reservorio de quimioterapia pectoral izquierdo, con su extremo distal en vena cava superior. No se observa linfonodos mediastínicos o hiliares aumentados de tamaño. Esqueleto torácico sin lesiones óseas traumáticas ni destructivas.
Impresión: Nódulo pulmonar derecho, sin cambios respecto a estudio previo.